TC de tórax
Descripción de hallazgos: Ateromatosis aórtica. El tronco innominado tiene buen calibre al igual que las arterias subclavia y carótida común de este mismo lado. Anastomosado a la arteria axilar proximal derecha se visualiza un by pass permeable, con una anastomosis de buen calibre, sin evidencias de estenosis ni trombos en su interior. Arteria carótida común izquierda de calibre normal. Placa calcificada excéntrica en el origen de la arteria subclavia izquierda que no disminuye significativamente el calibre vascular. A nivel del paso de la subclavia izquierda entre los músculos escalenos se observa una leve disminución del calibre, no significativo. Calcificaciones en la pared de la aorta descendente visible, la cual presenta calibre normal. Aorta ascendente de calibre conservado. No se observan alteraciones en el parénquima pulmonar.
Impresión: Calcificaciones parietales aórticas. By pass axilo bifemoral, permeable. Placa calcificada en el origen de subclavia izquierda, no significativa.